INFORME DE TC DE TÓRAX
DESCRIPCIÓN DE HALLAZGOS: Examen limitado por artefactos de movimiento respiratorio en cortes superiores. Árbol traqueo bronquial principal permeable. No se observa focos de condensación. Nódulo ovalado intracisural izquierdo de 10 mm, con aspecto de linfonodo intrapulmonar (imagen 111). No se identifican otros nódulos. Superficies pleurales y pericardio sin alteraciones. Corazón de tamaño normal. Grandes vasos mediastínicos de calibre y trayecto normales. Linfonodos axilares bilaterales y cervical inferior izquierdo redondeados, levemente aumentados de tamaño hasta 11 mm en el eje menor. No se observan lesiones traumáticas o destructivas del esqueleto torácico.
IMPRESIÓN: Pequeñas adenopatías axilares y cervical izquierda.